TOMOGRAFÍA COMPUTADA DE TÓRAX

HALLAZGOS:
Árbol traqueo-bronquial principal permeable. No se observan imágenes de condensación. Pequeño nódulo calcificado de 3 mm en el segmento apical-posterior del LSI, de aspecto benigno. Bandas atelectásicas bibasales. Superficies pleurales y pericardio sin alteraciones. Corazón de tamaño normal. Tronco de la arteria pulmonar mide 22 mm. Aorta de calibre normal, con numerosas placas hipodensas y algunas parcialmente calcificadas. Leve angulación del tercio medio de la arteria subclavia izquierda, sin estenosis significativa. Resto de los grandes vasos mediastínicos de trayecto y calibre normales. No se observan linfonodos mediastínicos aumentados de tamaño. Esqueleto torácico sin lesiones traumáticas ni infiltrativas evidentes. Cambios degenerativos de la columna dorsal.

IMPRESIÓN:
Bandas atelectásicas bibasales. Ateromatosis aórtica.